TC de tórax

Descripción de hallazgos:
Aorta torácica permeable y de calibre normal, sin imágenes parietales hiperdensas ni flap de disección. Algunas placas de ateroma parietales aórticas parcialmente calcificadas. Origen de troncos supraaórticos permeables. No se observan defectos de llene sugerentes de trombos en ramas arteriales pulmonares principales. Tronco de la arteria pulmonar a nivel de la bifurcación de calibre normal. Cámaras cardiacas de tamaño normal. Árbol tráqueo-bronquial principal permeable. Pulmones sin imágenes de condensación ni nódulos sospechosos. No se observa derrame pleural ni neumotórax. Linfonodos mediastínicos paratraqueales superiores e inferiores derechos, subaórticos, prevasculares, paracardiacos e hiliares derechos de hasta 11 mm. Imagen nodular de 15 mm en relación al istmo tiroideo. Colelitiasis.

Impresión diagnóstica:
Examen sin evidencias de síndrome aórtico agudo. Ateromatosis cálcica aórtica. Linfonodos mediastínicos levemente aumentados de tamaño.